TC de tórax
Descripción de hallazgos: Árbol tráqueo-bronquial principal permeable. No se observan imágenes de condensación. Nódulo de 5 mm en el lóbulo medio. Opacidades nodulares subpleurales bilaterales de aspecto benigno. Opacidades reticulares periféricas en ambos lóbulos inferiores, de predominio en las bases, posiblemente hipoventilatorias. No se observa derrame pleural. Linfonodos hiliares y mediastínicos normales. Grandes vasos mediastínicos de trayecto y calibre normal. Placas ateromatosas en cayado aórtico. El tronco de la arteria pulmonar mide 21 mm. Corazón de tamaño normal. Tiroides de estructura heterogénea. Fractura costal derecha de 11 costilla levemente desplazada. Fractura por aplastamiento parcial de T12.
Impresión diagnóstica: Pequeño nódulo pulmonar derecho de naturaleza indeterminada. Fractura costal derecha y parcial por aplastamiento de T12.